Informe de TC de tórax
Descripción de hallazgos: Vía aérea principal permeable, con algunas secreciones en el lumen de la tráquea. No se observa focos de condensación ni nódulos de carácter sospechoso. Pequeña opacidad alargada pulmonar basal anterior en el lóbulo inferior derecho, sin cambios. No se observa derrame pleural. Calcificaciones lineales apicales pleurales bilaterales, inespecíficas y sin cambios. Grandes vasos del mediastino permeables y de calibre conservado. Vena cava superior izquierda persistente, como variante anatómica. No se observa vena innominada. Corazón de tamaño aumentado, por leve dilatación del VI. No se observa derrame pericárdico. Pequeños nódulos tiroideos izquierdos hipodensos. No se observa adenopatías mediastínicas. Cambios quirúrgicos de esófago - entero anastomosis. Leve esclerosis de la plataforma inferior del cuerpo vertebral T11, inespecífica y sin cambios. No se observa lesiones óseas destructivas.
Impresión: Sin evidencia de diseminación secundaria y sin variaciones significativas.